TC de tórax
Hallazgos: Árbol tráqueo-bronquial principal permeable. Pulmones sin imágenes de condensación. Dos nódulos sólidos de 5 mm en el segmento basal lateral del LID (imágenes 204 y 208). Nódulo de 4 mm en el segmento basal posterior del LID (imagen 254) y de 3 mm en el segmento anterior del LSD (imagen 123). Nódulo en vidrio esmerilado de 6 mm en el segmento anterior del LSI (imagen 55). Nódulo de 6 mm en el segmento basal lateral del LII (imagen 252). Trazas a enfisema centrolobulillar. Superficies pleurales y pericardio sin alteraciones. Corazón de tamaño normal. Grandes vasos mediastínicos de trayecto y calibre normales. No se observa linfonodos mediastínicos aumentados de tamaño. Linfonodos axilares derechos de 9 mm, inespecíficos. Esqueleto torácico sin lesiones destructivas. En la mama derecha se identifica una lesión nodular de 27 mm de diámetro, de bordes irregulares, con realce heterogéneo y centro hipodenso, compatible con diagnóstico de referencia. Catéter de quimioterapia en la región pectoral izquierda, con extremo distal en vena cava superior.
Impresión diagnóstica: Nódulos pulmonares bilaterales de naturaleza indeterminada. Lesión nodular mamaria derecha de aspecto neoplásico, compatible con diagnóstico de referencia.